Tomografía computada de tórax
Descripción de hallazgos: Árbol traqueo-bronquial principal permeable. Engrosamiento del intersticio peribronquial bilateral, asociado a nódulos mal definidos de distribución peribroncovascular presentes en todo el parénquima pulmonar, con predominio en las bases pulmonares. Se observa al menos tres áreas de relleno alveolar, nodulares, mal definidas, con bordes espiculados, ubicadas en el segmento basal anterior del LII de 32 x 25 mm, en el segmento medial basal del LID de 21 x 20 mm, y más extensa en el segmento lateral del LM de 55 x 33 mm . Derrame pleural bilateral, más acentuado a izquierda. Pericardio sin alteraciones. Corazón de tamaño normal. Grandes vasos mediastínicos de trayecto y calibre normales. Adenopatía paratraqueal superior izquierda de 11 mm de diámetro. Esqueleto torácico sin lesiones traumáticas ni infiltrativas evidentes.
Impresión: Los hallazgos son compatibles con extenso compromiso parenquimatoso por sarcoma de Kaposi. La extensa condensación en el lóbulo medio posiblemente se encuentra en el contexto de su enfermedad, sin embargo no es posible descartar un compromiso infeccioso agregado. Leve derrame pleural bilateral, más acentuado a izquierda. Adenopatía paratraqueal izquierda.